Informe de TC de tórax
Hallazgos: Tráquea y bronquios principales permeables. Leve engrosamiento parietal bronquial difuso. En el parénquima pulmonar no se observan focos de condensación ni nódulos sospechosos. No se observa derrame pleural ni pericárdico. Corazón de tamaño conservado. Grandes vasos mediastínicos permeables y de calibre conservado. Linfonodos mediastínicos, hiliares y axilares de tamaño conservado. No se observan lesiones óseas traumáticas ni infiltrativas. Cambios degenerativos en columna vertebral, especialmente en la unión dorsolumbar. Nódulo con densidad adiposo de en la musculatura de la pared torácica derecha, a la altura del sexto espacio intercostal, de 7 x 17 mm, posiblemente lipoma. Leve aumento de tamaño de la glándula tiroides, con un nódulo hipodenso en el istmo de 7 mm.
Impresión: Bocio leve y nódulo tiroideo ístmico.